Informe de TC de tórax
Descripción de hallazgos: Árbol traqueo-bronquial principal permeable. Focos parcialmente delimitados de aumento de la densidad en vidrio esmerilado de predominio peribroncovascular en ambos lóbulos superiores, con engrosamiento septal liso y aumento de grosor de la pared bronquial. Moderado derrame pleural bilateral con atelectasia pasiva compresiva parcial de ambos lóbulos inferiores. No se identifica nódulos sospechosos. Corazón de tamaño aumentado, por crecimiento auricular. Leve derrame pericárdico. Tronco de la arteria pulmonar de 29 mm. Dilatación de la vena ácigos y hemiácigos. Resto de grandes vasos mediastínicos de trayecto y calibre normales. Ateromatosis cálcica en arco aórtico, ramas coronarias, ramas supra-aórticas y aorta descendente. Linfonodos mediastínicos de tamaño conservado. Fracturas en el arco costal anterior de T3 y T4, y del arco costal posterior de T9 y T10. Cambios degenerativos discales y espondilosis dorsal. Signos de daño hepático crónico, asociado a esplenomegalia, ascitis y prominentes várices esofágicas.
Impresión diagnóstica: Signos de edema pulmonar, focos de vidrio esmerilado en lóbulos superiores puede representar componente alveolar, o menos probable ser de naturaleza inflamatorio - Infecciosa. Moderado derrame pleural bilateral. Fracturas en el arco costal anterior de T3 y T4, y del arco costal posterior de T9 y T10 Signos de daño hepático crónico asociado a esplenomegalia, ascitis y várices esofágicas.